Tomografía computada de tórax

Antecedentes clínicos de hemoptisis. Hallazgos. Tráquea y bronquios principales permeables. Consolidación pulmonar en lóbulo inferior izquierdo que compromete segmentos superior y basales. Mide 7. 5 cm. Presenta bordes irregulares y vidrio esmerilado periférico que probablemente corresponda a fenómenos de hemorragia. Oblitera bronquios subsegmentarios adyacente y determina retracción cisural. Área quística en su interior de 9 mm. sugerente de cavitacion. Evidencia además nódulos satélite de hasta 15 mm adyacentes. Múltiples opacidades nodulares de hasta 10 mm en los distintas segmentos pulmonares bilaterales. Leve derrame pleural izquierdo. No se observa derrame pleural a derecha. Corazón de tamaño normal. Imagen de densidad metálica adyacente al VD de 3 mm , de carácter específico. Arteria pulmonar de calibre normal. Aorta de calibre y trayecto normales. Tronco vasculares supraaórticos permeables. Adenopatía en hilio pulmonar izquierdo de 10 mm. Adenopatía subcarinal de 17 mm, paratraqueal derecho, subaórticas y paraaórticas de 10 mm, así como periesofágica superior de 12 mm. No se identifican lesiones óseas destructivas. Suprarrenales sin lesiones.

Impresión:
Lesión del lóbulo inferior izquierdo sugerente de neoplasia broncogenica, menos probable foco neumónico. Múltiples nódulos pulmonares bilaterales. Adenopatías en hilio pulmonar izquierdo y en mediastino. Leve derrame pleural izquierdo.